Tomografía computada de tórax

Descripción de hallazgos:
Se logra adecuado contraste a nivel de arteria pulmonar y sus ramas segmentarias. No se identifican defectos de llene endoluminales compatibles con trombos. Arteria pulmonar aumentada de calibre, mide hasta 31 mm. de diámetro máximo. La relación ventrículo derecho - ventrículo izquierdo es menor a 1 y no se observa desviación del tabique interventricular hacia la izquierda. Aorta toráxica, troncos arteriales supra aorticos y arteria pulmonar de calibre normales y permeables. Placas de ateromatosis calcica aorticas. Nódulo de 6 mm en el segmento superior del LID. Escaso enfisema subpleural en las bases, con áreas de atenuación en vidrio esmerilado, retículo intralobulillar y engrosamiento septal interlobulillar. Corazón aumentado de tamaño normal, sin derrame pericardico. Árbol tráqueo-bronquial principal de calibre normal y permeable. No hay derrame pleural ni neumotórax. No se observa linfonodos mediastínicos mayores a 10 mm. Existen fracturas parcialmente desplazadas a nivel de las uniones condrocostales de la 4, 5 y 6ta costillas izquierdas.

Impresión diagnóstica:
Examen negativo para tromboembolismo pulmonar actual. Fracturas condrocostales múltiples izquierdas. Cardiomegalia, con algunos signos sugerentes de hipertensión pulmonar. Nódulo pulmonar derecho de naturaleza indeterminada. Los hallazgos pulmonares descritos hacia las bases son inespecificos. Correlacionar con clínica y controlar según evolucion. Ateromatosis calcica de aorta toraxica.